TC de tórax
Descripción de hallazgos: Árbol traqueo-bronquial principal permeable. Pulmones adecuadamente insuflados, sin imágenes de condensación. Pequeño nódulo calcificado derecho, benigno (imagen 89). Nódulos pulmonares sólidos que se controlan, 3 en el segmento lateral del lóbulo medio de 3mm, 5mm y 8 mm (imágenes 186, 157 y 139 de la serie 1, respectivamente), los dos de mayor tamaño presentan pequeñas calcificaciones y no muestran cambios respecto estudio previo disponible. También existen otras pequeñas opacidades nodulares, todas menores de 4 mm, a modo ejemplo en el lóbulo superior derecho (imágenes 91 y 119, serie 1), en segmento basal lateral del lóbulo inferior izquierdo (imagen 173), segmento basal posterior del lóbulo inferior derecho (imagen 111, serie 3), subpleural en segmento superior del lóbulo inferior izquierdo (imagen 68), las cuales tampoco han variado significativamente. Superficies pleurales y pericardio sin alteraciones. Corazón de tamaño normal. Grandes vasos de trayecto y calibre conservados. Aorta con calcificaciones parietales en el arco. Calcificación parietal tronco arterioso braquiocefálico derecho. Esqueleto torácico sin lesiones agresivas evidentes. Cambios degenerativos en columna dorsal. Glándula tiroides aumentada de tamaño, con nódulo izquierdo de 13 mm con pequeña calcificación.
Impresión diagnóstica: Pequeños nódulos pulmonares incidentales bilaterales, estables en tamaño y número respecto a estudio previo. En pacientes de bajo riesgo, pueden ser controlados entre 18-24 meses de estimarse clínicamente necesario. Ateromatosis aórtica y de vasos supraaórticos. Bocio y nódulo tiroideo izquierdo.